TOMOGRAFÍA COMPUTADA DE TÓRAX

HALLAZGOS:
Tráquea y bronquios fuentes de calibre normal, permeables. No se observa linfonodos mediastínicos mayores de 10 mm en el eje menor. Corazón de tamaño normal, sin signos de derrame pericárdico. Estructuras vasculares mediastínicas de aspecto tomográfico normal. Volúmenes pulmonares conservados. Nódulo pulmonar de aspecto indeterminado en el segmento anterior del lóbulo superior derecho de 4.5 mm. Nódulo calcificado en el segmento lateral del lóbulo medio de 3 mm. No hay signos de derrame pleural. No se observan alteraciones óseas.